TC de tórax

Descripción de hallazgos:
Tráquea y bronquios principales permeables. Estructuras vasculares mediastínicas de trayecto y calibre normales. No se observa linfonodos mediastínicos aumentados de tamaño. Corazón de tamaño normal. Pericardio fino. No se observa foco de condensación. No se observan nódulos pulmonares sospechosos. Superficie pleural y lisa. Diminución difusa la paciente alteración del hígado.

Impresión diagnóstica:
Examen sin hallazgos patológicos significativos en tórax. Hallazgos compatible con esteatosis hepática.